Tomografía computada de tórax
Hallazgos: Examen técnicamente adecuado, con buena opacificación de la arteria pulmonar y sus ramas. No se observan defectos de llene en el árbol arterial pulmonar compatibles con trombos. Tronco de la arteria pulmonar de 27 mm de diámetro. Cámaras cardiacas de tamaño conservado, con relación VD/VI < 1. Grandes vasos mediastínicos sin alteraciones. No se observan linfonodos mediastínicos aumentados de tamaño. Superficies pleurales y pericardio sin alteraciones. Árbol traqueo-bronquial principal permeable. Múltiples focos en vidrio esmerilado, algunos de ellos con áreas de condensación, redondeados, de predominio periférico, ubicados en ambos lóbulos superiores y medio. Focos de condensación basales posteriores en ambos lóbulos inferiores. Atelectasias basales subsegmentarias. Cambios degenerativos de columna vertebral.
Impresión: Examen sin evidencias de tromboembolismo pulmonar. Hallazgos descritos son altamente sugerentes de neumonía por covid.